Informe de TC de tórax

Descripción de hallazgos:
Tráquea y bronquios principales, permeables. Secreciones traqueales y leve engrosamiento bronquial. Pequeña área de hiperinsuflación pulmonar apical izquierda. No se han agregado imágenes de condensación. Resolución parcial de las atelectasias bibasales, persistiendo atelectasia subsegmentaria en lóbulo inferior izquierdo. Engrosamiento parenquimatoso apical derecho, con pequeña calcificación, de aspecto residual. Nódulo de 5 mm segmento apical del lóbulo superior derecho sin cambios. No se observa derrame pleural. Pericardio sin alteraciones. Corazón levemente aumentado de tamaño. Calcificaciones en arterias coronarias. Grandes vasos mediastínicos de calibre y trayecto normales. Placas de ateroma mixtas aórticas, con una placa hipodensa de mayor tamaño en el cayado. No se identifican linfonodos mediastínicos mayores de 10 mm. Ascenso la unión esofagogástrica, asociado a engrosamiento parietal en esófago distal. Asocia la presencia de linfonodos periesofágicos adyacente de hasta 8 mm. No se observa dilatación del esófago proximal. Esqueleto torácico sin lesiones de aspecto infiltrativo evidentes. Fracturas costales izquierdas con signos de consolidación en evolución.

Impresión:
Engrosamiento parietal en esófago distal, inespecífico. Asocia la presencia pequeñas adenopatías periesofágicas. Se sugiere evaluación dirigida. Nódulo pulmonar apical derecho, sin cambios. Ateromatosis aortocoronaria. Fracturas costales izquierdas con signos de consolidación en evolución. Pequeña hernia hiatal.